TC de tórax

Hallazgos:
Aorta de calibre conservado, con algunas placas de ateroma calcificadas que no determinan estenosis significativa. No se observa flap de disección, hematoma intramural ni signos de sangrado activo. Vasos supraaórticos permeables. Como variante anatómica se observa origen común de la carótida izquierda y el tronco braquiocefálico. Corazón de tamaño normal. Válvula mitral protésica, adyacente al aspecto lateral de la prótesis se observa un engrosamiento hipodenso de 5 mm de espesor, pudiera ser postquirúrgico. Electrodos epicárdicos. Leve derrame pericárdico. Colección líquida de morfología lenticular, con aisladas burbujas de gas, con realce parietal, de ubicación paracardíaca derecha de 49 x 17 mm, adyacente a uno de los electrodos epicárdicos, determina leve compresión de la desembocadura de la vena cava superior y de la orejuela derecha. Tronco de la arteria pulmonar de calibre normal. Aisladas burbujas de gas en el mediastino anterior. Linfonodos mediastínicos de tamaño conservado. Derrame pleural bilateral leve a moderado. Vía aérea principal permeable. Tubo traqueal a 28 mm de la carina. Adquisición en espiración. Atelectasias parcial de los lóbulos inferiores. Foco de condensación en el segmento superior del lóbulo inferior derecho. Nódulo pulmonar sólido de 7 mm en segmento lateral del lóbulo medio (imagen 143), posiblemente linfonodo intrapulmonar. Leve engrosamiento septal liso pulmonar bilateral. Catéteres venosos centrales yugular y subclavio derechos, ambos con extremos en vena cava superior. Sonda enteral avanzada a abdomen. Amarres metálicos de esternotomía en línea media, continuos. Sin lesiones óseas de carácter agresivo.

Impresión diagnóstica:
Colección líquida paracardíaca derecha. Derrame pleural bilateral leve a moderado y leve derrame pericárdico. Foco de condensación basal derecho. Algunos signos de congestión pulmonar.